Informe de TC de tórax
Hallazgos: Árbol traqueo bronquial principal permeable. No se observa nódulos pulmonares de aspecto sospechoso ni focos de condensación. Superficie pleural y pericardio sin alteraciones. Corazón de tamaño normal. Grandes vasos mediastínicos de trayecto y calibre normal. El tronco de la arteria pulmonar mide 27 mm. No observo linfonodos mediastínicos mayores a 10 mm. Esqueleto torácico sin lesiones óseas traumáticas ni destructivas. Reservorio de quimioterapia pectoral derecho, con extremo distal de catéter en aurícula derecha. Leve engrosamiento dermo-epidérmico de la región pectoral superior izquierda, inespecífico. Nódulo sólido paratraqueal superior derecho de 14 mm, impresiona depender del lóbulo tiroideo derecho.
Impresión diagnóstica: Estudio sin evidencia de diseminación torácica.